TC de tórax
Hallazgos: Árbol traqueo- bronquial principal permeable. No se identifica imágenes de condensación ni nódulos sospechosos. Persiste derrame pleural leve a izquierda. Se ha resuelto derrame pleural derecho. Corazón de tamaño conservado. Pericardio sin alteraciones. Ateromatosis coronaria. El tronco de la arteria pulmonar mide 34 mm. Resto de grandes vasos mediastínicos de trayecto y calibre conservado. Ateromatosis de aorta torácica y de vasos supraaórticos. Adenopatías paracardíacas derechas de discreto menor tamaño que en estudio previo. Catéter central de inserción periférica a derecha, con extremo distal en vena cava superior. Esqueleto torácico sin lesiones óseas de aspecto agresivo. Nódulo tiroideo derecho hipodenso de 20 mm.
Impresión diagnóstica: Resolución del derrame pleural derecho. Derrame pleural izquierdo leve. Dilatación del tronco de la arteria pulmonar, que podría reflejar hipertensión pulmonar. Ateromatosis aortocoronaria.